Informe de TC de tórax
Descripción de hallazgos: Artefacto de movimiento que dificulta la evaluación de las imágenes. Árbol traqueo-bronquial principal permeable. Se observa contenido endotraqueal sugerente de material mucoso. Pulmones moderadamente insuflados, no se observa imágenes de condensación ni nódulos mayores de 3mm. No se observa derrame pleural, neumotórax ni derrame pericárdico. Corazón de tamaño normal. Grandes vasos mediastínicos de trayecto y calibre normales. Placas de ateromatosis cálcica aorticas. No se observan linfonodos mediastínicos aumentados de tamaño.
Impresión: Ateromatosis cálcica aortica.